TC de tórax

Hallazgos:
Árbol traqueo-bronquial principal permeable, con escasas secreciones traqueales. Estabilidad de los nódulos pulmonares bilaterales menores de 4 mm. El nódulo sólido del segmento basal posterior del lóbulo inferior izquierdo (imagen 204), mide 4 mm, sin cambios. No han aparecido nuevos nódulos. No se aprecia imágenes de condensación. Persiste el tenue retículo subpleural bilateral, sin cambios significativos respecto a estudio previo. Superficies pleurales y pericardio sin alteraciones. Corazón de tamaño normal. Grandes vasos mediastínicos de trayecto y calibre normales. Ateromatosis aórtica. Persiste la leve dilatación de las arterias bronquiales hasta 3 mm. No se observan linfonodos mediastínicos aumentados de tamaño. Reservorio de quimioterapia en región pectoral derecha con extremo distal en vena cava superior. Esqueleto torácico sin lesiones traumáticas ni infiltrativas evidentes. Nódulos tiroides bilaterales de hasta 10 mm, sin cambios. Lesión de estirpe lipomatosa en la pared costal derecha, sin cambios.

Impresión:
Control de cáncer de colon operado, con pequeño nódulo pulmonar en lóbulo inferior izquierdo, sin cambios. Persiste el fino retículo periférico bilateral, sugerente de enfermedad pulmonar difusa. Resto sin cambios.